DESCRIPCIÓN DE HALLAZGOS:
Árbol tráqueo-bronquial principal permeable. Arco aórtico a derecha. Aorta ascendente de 40 mm. Homoinjerto de arteria pulmonar parcialmente calcificado. Tronco de la arteria pulmonar y ramas derechas dilatadas. El tronco mide 33 mm, el tronco anterior 20 mm y la rama interlobar 33 mm . Cisura accesoria de la vena acigos en lóbulo superior derecho (variante anatómica). Linfonodo mediastínico superior retrotraqueal izquierdo de 17 x 20 mm. No se observa adenopatías hiliares. Pulmones bien insuflados, sin imágenes de condensación ni nódulos. Corazón aumentado de tamaño a expensas de cámaras derechas. Imágenes radiodensas en la región perimembranosa del tabique interventricular, posiblemente por reparación de CIV. Calcificación pericárdica en el surco atrioventricular izquierdo. Asas de alambre en esternotomía media.

IMPRESIÓN:
Adenopatía mediastínica retrotraqueal superior izquierda. Aorta a derecha. Homoinjerto de arteria pulmonar parcialmente calcificada. Dilatación del tronco de la arteria pulmonar y ramas derechas. Probable CIV reparada.